DESCRIPCIÓN DE HALLAZGOS: Árbol tráqueo-bronquial principal permeable. Grandes vasos mediastínicos de trayecto y calibre normal. Placas ateromatosas calcificados en aorta. Numerosos nódulos pulmonares bilaterales. Un nódulo lingular que media 2,3 cm. mide 2,65 cm. Uno del lobulo medio que media 2,1 cm. mide 2,1. Uno del segmento basal medial de lobulo inferior derecho que media 2 cm, mide 2 cm. Muchos de los restantes nodulos de menor tamaño han experimentado crecimiento. Uno del segmento superior del lobulo inferior derecho que media 1 cm , mide 1,3 cm. Uno del segmento basal anterior del lobulo inferior derecho que media 1,45 cm mide 1,88 cm. Los restantes nodulos permanecen estables. Una opacidad nodular de contorno irregular que habia aparecido en el segmento basal lateral del lobulo inferior izquierdo ha prácticamente desaparecido por lo que probablemente mas bien correspondia a un foco neumónico. Persisten opacidades en vidrio esmerilado periférico subpleurales y engrosamientos reticulares intralobulillares sin variaciones. No se observa derrame pleural. Adenopatías mediastínicas aortopulmonares, subcarinales y prevasculares sin variaciones. Corazón de tamaño normal.
IMPRESIÓN DIAGNÓSTICA: Control de cáncer de mama, que muestran aumento de tamaño de algunas lesiones pulmonares. Adenopatías hiliares y mediastínicas sin variaciones Enfermedad intersticial difusa, sin variaciones